TC de tórax

Hallazgos:
Examen técnicamente adecuado, con buena opacificación de la arteria pulmonar y sus ramas. No se observan defectos de llene en el árbol arterial pulmonar compatibles con trombos. Tronco de la arteria pulmonar mide 28 mm. Cámaras cardiacas de tamaño conservado, con relación VD/VI < 1. Grandes vasos mediastínicos sin alteraciones. Ateromatosis del arco aórtico. Adenopatías paratraqueal derecha y subaórtica de hasta 12 mm, de aspecto reactivo. Superficies pleurales y pericardio sin alteraciones. Árbol traqueo-bronquial principal permeable. Han aumentado de tamaño los focos neumónicos correspondiendo actualmente a extensas condensaciones, y han aparecido otros nuevos en todos los restantes segmentos pulmonares. Esqueleto torácico sin lesiones agresivas. Nódulo adyacente a la suprarrenal izquierda sin cambios.

Impresión:
Examen sin evidencias de tromboembolismo pulmonar. Marcada progresión del compromiso pulmonar con mayor extensión y condensación de los focos conocidos y aparición de otros nuevos. Leve enfisema pulmonar. Resto sin cambios.